Informe de TC de tórax
Descripción de hallazgos: Árbol traqueo-bronquial principal permeable, con impactaciones mucosas. Bronquiectasia varicosa en el segmento basal anteromedial del lóbulo inferior izquierdo. Leve enfisema centrolobulillar. No se observa imágenes de condensación y ha desaparecido imagen de vidrio esmerilado en el lóbulo inferior izquierdo y el relleno alveolar apicoposterior del lóbulo superior izquierdo. Persistencia de nódulos pulmonares presentes en estudio previo, sin variaciones de tamaño: de 3 mm (54) y otro de 8 mm (76) en el lóbulo superior izquierdo; de 5 mm (43) y otro poligonal de 5 mm (56) en el segmento apical del lóbulo superior derecho y de 3 mm (87) en el segmento posterior del lóbulo superior derecho. Engrosamiento pleural en ambos ápices pulmonares, que impresiona secuelar. Pericardio fino, sin derrame. Corazón de tamaño normal. Grandes vasos mediastínicos de calibre y trayecto conservados. Calcificaciones de la aorta. Adenopatía paratraqueal baja derecha de 12 mm. No se observan lesiones traumáticas ni infiltrativas evidentes. Nódulo mamario derecho sólido de 15 mm.
Impresión: Resolución del nódulo en vidrio esmerilado del lóbulo inferior izquierdo y del foco de relleno alveolar del lóbulo superior izquierdo. Enfisema pulmonar. Pequeños nódulos pulmonares sin cambios respecto a estudio previo. Adenopatía paratraqueal inferior derecha. Ateromatosis cálcica aórtica. Nódulo mamario derecho.